Tomografía computada de tórax

Hallazgos:
Vía aérea central permeable. No se observan focos de condensación ni nódulos sospechosos. Nódulo sólido subpleural poligonal de 4 mm en el segmento posterior de lóbulo superior derecho (imagen 107), con características de un linfonodo intrapulmonar. Fino retículo subpleural en el aspecto posterior de ambos lóbulos inferiores, ya visualizado en de superiores de la TC de abdomen y pelvis de julio. Superficies pleurales sin alteraciones. Corazón de tamaño normal. No se observa derrame pericárdico. Grandes vasos mediastínicos de trayecto y calibre normales. Tampoco se identifican lesiones óseas infiltrativas.

Impresión:
Sin evidencia de diseminación torácica. Fino retículo subpleural de lóbulos inferiores, inespecífico, sin cambios respecto a TC de julio.